HALLAZGOS:
Aorta torácica permeable, de trayecto conservado. No se identifican flap de disección ni hematoma parietal. Medidas de la aorta torácica: - Plano valvular aórtico: 25 x 31 mm. - Porción sinusal: 29 x 30 x 33 mm. - Unión sino-tubular: 28 x 31 mm. - Aorta ascendente proximal: 35 x 36 mm. - Aorta ascendente distal: 33 x 31 mm. - Arco aórtico transverso: 26 x 31 mm. - Istmo: 23 x 27 mm. - Aorta descendente proximal: 33 x 36 mm - Aorta a nivel del diafragma: 27 x 28 mm. Troncos supraaórticos permeables, sin placas de ateroma, elongados, el arco distal también está elongado. Como variante anatómica se identifica arteria subclavia derecha aberrante y origen común de las arterias carótidas comunes. Dilatación de la arteria subclavia derecha aberrante proximal hasta 37 x 38 mm y del origen de la arteria subclavia izquierda hasta 23 x 22 mm. Tronco de la arteria pulmonar de calibre normal, mide 28 mm de diámetro. No se identifican trombos en sus ramas principales. Dilatación del ventrículo izquierdo, con diámetro diastólico final de 65 mm, no se observan alteraciones de la motilidad segmentaria, fracción de eyección conservada (61%). Paredes ventriculares izquierdas de grosor conservado, la pared septal mide 11 mm y la pared lateral 10 mm. No se observa derrame pericárdico. Arterias coronarias permeables, con calcificaciones. Válvula aórtica morfológicamente con tres velos pero funcionalmente bicúspide por fusión de los velos coronarios. Tanto los velos de la válvula mitral, de la válvula aórtica se encuentran algo engrosados, identificándose una imagen nodular de 5 mm de la unión de los velos coronarios y posible rotura del velo coronario izquierdo. No se observa colecciones perivalvulares. Linfonodos mediastínicos de tamaño normal. Superficies pleurales sin alteraciones. Árbol traqueo-bronquial principal permeable. Pulmones adecuadamente insuflados, sin imágenes de condensación ni nódulos. Esqueleto torácico sin lesiones traumáticas ni infiltrativas evidentes.

IMPRESIÓN:
Válvula aórtica bicúspide funcional, con engrosamiento nodular que puede corresponder a una vegetación. Dilatación de aorta descendente proximal y del origen de la arteria subclavia izquierda. Arteria subclavia derecha aberrante, con aneurisma proximal. Dilatación ventricular izquierda con fracción de eyección conservada.